TC de tórax
Descripción de hallazgos: Árbol tráqueo-bronquial principal permeable. Grandes vasos mediastínicos de trayecto y calibre normales. Pulmones bien insuflados, sin imágenes de condensación. Nódulo de 4 mm en el segmento anterior del LSD , estable. No se observa derrame pleural. No se observa linfonodos mediastínicos aumentados de tamaño. Corazón de tamaño normal. Calcificaciones en el plano valvular aórtico. Esófago aumentado de calibre, con contenido líquido-aéreo.
Impresión: Nódulo pulmonar estable. Esófago dilatado.